Informe de TC de tórax

Antecedentes clínicos:
Hematoma intramural aórtico.

Descripción de hallazgos:
Persiste el hematoma intramural aórtico de leve menor grosor al correlacionar con estudio abdominal anterior. En la aorta descendente el hematoma medía 13 mm y mide 11 en este control. El hematoma se extiende al cayado y la aorta ascendente hasta las cercanías de la raíz. A este nivel el grosor del hematoma alzanza hasta 7 mm. Troncos supraaórticos permeables y de calibre conservado, sin evidencia de disección, hematoma o estenosis. La aorta ascendente mide 36 mm, descendente proximal 36 mm y descendente distal hasta 42 mm. El nacimiento de las arterias coronarias normales. Arteria pulmonar de calibre conservado. Corazón de tamaño normal. Persiste el derrame pericárdico de aspecto hemático, sin cambios significativos. En el territorio vascular pulmonar no se observan evidentes trombos. Derrame pleural bilateral de similar al estudio previo, mayor a izquierda. Catéter venoso en vena cava superior. Parénquima pulmonar sin variaciones. Troncos abdominales visibles y aorta abdominal permeable. Imagen de disección previa al Stent.

Impresión:
Hematoma intramural aórtico con compromiso de la aorta ascendente y hemopericardio sin cambios significativos al comparar con estudio anterior. Derrame pleural bilateral mayor a izquierda. Resto del estudio sin cambios.